Hallazgos: Vía aérea principal permeable. No se observa focos de condensación. Pequeño nódulo subpleural de 3 mm en el lóbulo medio, estable en tamaño. Mínimo enfisema centrolobulillar bilateral. No se observa derrame pleural. Superficies pleurales lisas. Grandes vasos mediastínicos de calibre conservado. Corazón de tamaño normal. Linfonodos mediastínicos de tamaño normal. Reservorio de quimioterapia en pared torácica anterior derecha con catéter con extremo en vena cava superior.
Impresión: Pequeño nódulo pulmonar derecho benigno (estabilidad por más de 3 años). Leve ateromatosis cálcica aórtica. Mínimo enfisema pulmonar.